Informe de TC de tórax

Hallazgos:
Vía áerea traqueo bronquial permeable. Persisten múltiples nódulos pulmonares sólidos bilaterales, de mayor tamaño con respecto a estudio previo. Por ej. El mayor de ellos ubicado en segmento basal lateral del LID mide 31 mm (previo 25 mm). En el lado izquierdo un nódulo del segmento superior del lóbulo inferior que medía 16 mm mide 22 mm y otro en la región basal que medía 16 mm mide 25 mm. No se identifican nuevas lesiones. Superficies pleurales y pericárdicas sin alteraciones. Corazón de tamaño normal. Ateromatosis coronaria. Grandes vasos mediastínicos de trayecto normal. Ateromatosis aórtica, con placas mixtas en aorta descendente. Cambios degenerativos de columna dorsal. Puente óseo entre el 5to y 6to arco costal derecho.

Impresión diagnóstica:
Aumento de tamaño de nódulos pulmonares. Ateromatosis aorto-coronaria.